Tomografía computada de tórax
Antecedentes: Obs tromboembolismo pulmonar. TVP.
Hallazgos: En el territorio vascular pulmonar se observan defectos de llene lineal para el segmento anterior del LSD, segmento apical del LSD y segmento medial del LM. El tronco de la arteria pulmonar es de calibre normal, mide 20 mm. Corazón de tamaño normal. La relación VD, - VI es menor de 1. No se observan trombos intracavitarios. Aorta torácica de trayecto y calibre conservado. No se observan linfonodos hiliares o mediastínicos aumentados de tamaño. Superficies pleurales normales, sin derrame. Tráquea y bronquios permeables, de calibre normal. No se observan focos de condensación ni nódulos sospechosos. No se observan lesiones óseas.
Impresión: Hallazgos compatibles con tromboembolismo pulmonar, sin signos de sobrecarga ventricular derecha.